Informe de TC de tórax
Hallazgos: Vía aérea principal permeable. No se observa focos de condensación. Pequeño nódulo sólido de 4 mm en el segmento apical del lóbulo superior derecho (imagen 90). Nódulo de 3 mm en el segmento basal posterior del lóbulo inferior derecho (imagen 222). No se observa derrame pleural. Superficie pleural lisa. Grandes vasos mediastínicos permeables y de calibre normal. Corazón de tamaño conservado. No se observa derrame pericárdico. No se identifica adenopatías mediastínicas, hiliares ni axilares. Esqueleto torácico sin lesiones traumáticas o infiltrativas.
Impresión diagnóstica: Pequeños nódulos pulmonares derechos, de naturaleza indeterminada.